Tomografía computada de tórax
Descripción de hallazgos: Neoplasia oculta, anemia, sospecha de neoplasia gastro intestinal. Hallazgos. Vía aérea principal permeable. Secreciones traqueales. No se observa focos de condensación ni nódulos pulmonares de carácter sospechoso. Grandes vasos mediastínicos permeables y de calibre conservado. Placas de ateroma parcialmente calcificadas parietales aórticas y en troncos supraaórticos. Corazón de tamaño normal. Calcificaciones coronarias. No se observa derrame pericárdico. Linfonodos paratraqueal inferior derecho, paracardíaco derecho y en cadena mamaria interna derecha aumentados de tamaño, mayor de 14 mm en el eje menor paratraqueal inferior. No se observa derrame pleural ni nódulos en la superficie pleural. Pequeña hernia hiatal, con contenido adiposo. Cambios degenerativos vertebrales, no se observan lesiones óseas de carácter agresivo.
Impresión: Adenopatías paracardíaca, paratraqueal inferior y mamaria interna derechas. Ateromatosis aortocoronaria.